Tomografía computada de tórax
Hallazgos: Vía aérea principal permeable. Pulmones bien insuflados, sin imágenes de condensación. Nódulo pulmonar sólido de 7 mm en segmento posterior del lóbulo superior derecho (imagen 86), de 4 mm en la língula (imagen 209) y de 5 mm en el segmento basal anteromedial del lóbulo inferior izquierdo (242). Atelectasias subsegmentarias en ambas bases pulmonares. Enfisema paraseptal leve. Superficies pleurales sin alteraciones. Tronco de la arteria pulmonar dilatado, mide 37 mm. Aorta de calibre conservado. Corazón de tamaño aumentado a expensas de ventrículo derecho, mide 45 mm. Leve derrame pericárdico. Adenopatía hiliares derechas y subcarinales de hasta 11 mm. Pequeña adenopatía en cadena mamaria interna derecha de 6 mm, otra adyacente a la vena cava inferior, de 9 mm. Algunos linfonodos axilares bilaterales agrupados, de morfología conservada. Fractura consolidada del octavo arco costal izquierdo. Leve acuñamiento anterior de cuerpos vertebrales dorsales bajos y lumbares altos. Neumoraquia leve que puede estar en contexto de punción lumbar previa. Nódulo tiroideo derecho de 9 mm.
Impresión: Pequeños nódulos pulmonares bilaterales, indeterminados. Signos de hipertensión pulmonar . Leve derrame pericárdico. Mínimo enfisema pulmonar. Adenopatías mediastínicas e hiliares derechas y en cadena mamaria interna derecha. Pequeño nódulo tiroideo derecho.